Descripción de hallazgos: Aorta de calibre normal. No se observa imágenes parietales espontáneamente hiperdensas ni flap de disección. Prótesis valvular aórtica. No se observa alteraciones perivalvulares. Arterias coronarias permeables, de trayecto y calibre normales en sus porciones evaluables. Troncos supraaórticos, tronco celiaco, arteria mesentérica superior y arterias renales permeables a nivel del origen, sin evidencias de disección. Cámaras cardiacas de tamaño normal. El tronco de la arteria pulmonar mide 21 mm. No se observa linfonodos mediastínicos mayores de 10 mm. Vía aérea principal permeable. Pulmones sin imágenes de condensación. No se observa derrame pleural ni neumotórax. Suturas metálicas de esternotomía continuas.
Impresión: Prótesis valvular aórtica. Estudio angiográfico de aorta torácica sin evidencias de hematoma intramural.